Tomografía computada de tórax
Hallazgos: Cambios postquirúrgicos de lobectomía inferior derecha. Tráquea y bronquios principales permeables. Secreciones bronquiales. Resolución de los focos de aumento atenuación en vidrio esmerilado y de leve relleno alveolar en el lóbulo inferior izquierdo. Disminución significativamente de las opacidades nodulares centrolobulillares peribronquiales y de los focos de aumento atenuación en vidrio esmerilado en el lóbulo superior derecho y en el lóbulo medio. Opacidad pulmonar focal alargada basal derecha y pequeño nódulo en vidrio esmerilado en el segmento basal lateral del lóbulo inferior izquierdo de 3 mm (Imágenes 179 y 243 respectivamente), sin cambios. No han aparecido otros nódulos de aspecto sospechoso. Superficies pleurales y pericardio sin alteraciones. Corazón de tamaño normal. Calcificaciones coronarias. Grandes vasos mediastínicos de trayecto y calibre conservado. No se observan linfonodos mediastínicos aumentados de tamaño, algunos de ellos están calcificados. Lesión esclerótica del aspecto lateral del 7mo arco costal derecha, sin cambios. No se observan lesiones óseas de aspecto agresivo. Cambios degenerativos de columna dorsal. Pequeños nódulos hepáticos izquierdos de aspecto quístico, sin cambios significativos.
Impresión diagnóstica: Examen sin hallazgos sugerentes de recidiva o diseminación torácica. Disminución significativa de los signos inflamatorios - infecciosos de la vía aérea distal y peribronquial. Resto sin cambios significativos.